Informe de TC de tórax
Hallazgos: Tráquea y bronquios de calibre normal, permeables. Bandas atelectásicas en el segmento medial del lóbulo medio . Dos granulomas calcificados de 3 mm en segmento lateral del lóbulo medio. Discreto engrosamiento de las paredes bronquiales hasta nivel subsegmentario. Espacios pleurales sin evidencia de derrame. Corazón de tamaño normal. Arteria pulmonar de calibre normal. Aorta de calibre normal, discretamente elongada . Vena cava superior y tronco vasculares supra aórticos de calibre normales. No se identifican adenopatías mediastínicas ni axilares. Dilatación del esófago. Pared torácica sin lesiones. No se identifican lesiones óseas traumáticas ni destructivas. Pequeña hernia de Bochdalek posterolateral derecha con contenido graso de 5 cm, sin signos de complicación.
Impresión: Bandas atelectasicas en lóbulo medio Aumento de grosor de las paredes bronquiales posiblemente en relación a hábito tabáquico. Dilatación del esófago.